Tomografía computada de tórax

Hallazgos:
Examen limitado por artefacto de movimiento. Árbol traqueo-bronquial principal permeable. Pulmones hipoinsuflados. Pequeño foco de condensación en el segmento apicoposterior del lóbulo superior izquierdo. Atelectasias subsegmentarias en lóbulo medio y basales derechas. Mínimo derrame pleural laminar derecho. Pericardio sin alteraciones. Corazón aumentado de tamaño, con leve aumento de tamaño de ambos ventrículos. Grandes vasos mediastínicos de trayecto conservado. Aumento de calibre de la arteria pulmonar, mide hasta 36 mm. No se observan signos de sobrecarga ventricular derecha. Pequeñas placas de ateroma calcificadas aórticas. Calcificaciones en el plano valvular mitral. Algunos vasos venosos dilatados en la pared toráxica anterior. No se observan linfonodos mediastínicos aumentados de tamaño. Esqueleto torácico sin lesiones.

Impresión:
Pequeño foco de condensación del lóbulo superior izquierdo. Discreto derrame pleural laminar derecho. Aumento de calibre de arteria pulmonar, que puede estar en contexto de hipertensión pulmonar. Leve cardiomegalia. Calcificaciones en el plano valvular mitral. Leve ateromatosis aórtica. Circulación colateral venosa en la pared anterior torácica.